TOMOGRAFÍA COMPUTADA DE TÓRAX
DESCRIPCIÓN DE HALLAZGOS: Árbol tráqueo-bronquial principal permeable. Tapones mucosos en la vía aérea distal. Nódulo sólido de bordes irrgulares mide 22 x 23 x 27 mm en sus ejes trasverso, anteroposterior y cefalocaudal respectivamente, en relación a los bronquios segmentarios anteriores del LSD. Pequeños nódulos calcificados y bandas parenquimatosas de aspecto residual en lóbulo superior izquierdo. Focos de condensación en segmentos posteriores de los lóbulos inferiores, con nódulos satélites centrolobulillares, que tienden a confluir y algunos a distribuirse en "árbol en brote ", comprometiendo el resto de los lóbulos inferiores, lóbulo medio y, en menor medida, la língula. Objeto metálico ovalado de 11 mm en el segmento anterior del LSD. Enfisema centrolobulillar moderado. No se observa derrame pleural. Pericardio sin alteraciones. Corazón de tamaño normal. Grandes vasos mediastínicos permeables, de trayecto y calibre normal. Ateromatosis parcialmente calcificadas aórtica y troncos supraaórticos. Placas parietales calcificadas de las arterias coronarias. Adenopatía subcarinal de 15 mm, paratraqueal inferior izquierda de 11 mm, paratraqueales superiores derechas y otras hiliares derechas de 12 mm y otra parcialmente calcificada de 13 mm. Fracturas arcos costales anteriores bilaterales de aspecto antiguo. No se observa lesiones óseas infiltrativas.
IMPRESIÓN: Focos de condensación y nódulos centrolobulillares bilaterales, de predominio en lóbulos inferiores, compatible con neumonía multifocal. Entre los diagnósticos diferenciales considerar aspiración e infección por micobacterias. Nódulo pulmonar del LSD, de aspecto neoplásico. Adenopatías mediastínicas e hiliares. Enfisema pulmonar moderado. Ateromatosis aortocoronaria.